Informe de TC de tórax

Descripción de hallazgos:
Árbol tráqueo-bronquial principal permeable. Pulmones bien insuflados, sin imágenes de condensación. Se observa nódulo de 2.5 mm en segmento apical de LSD y de 2.3 mm en segmento basal anteromedial de LII. No se observa derrame pleural. Grandes vasos mediastínicos de trayecto y calibre normal. Tronco de arteria pulmonar mide 22 mm. Corazón de tamaño normal. No se observa linfonodos mediastínicos, axilares ni supraclaviculares mayores a 1 cm.

Impresión:
Dos pequeños nódulos pulmonares menores de 3 mm. de naturaleza indeterminada.